TC de tórax

Hallazgos:
Tráquea y bronquios principales permeables. Divertículo traqueal posterolateral derecho. Pulmones de arquitectura conservada, no se evidencia condensaciones ni signos de enfermedad intersticial. Pequeño nódulo calcificado en el segmento apical del lóbulo superior derecho, sin cambios. Persiste pequeño nódulo poligonal de 4 mm en el segmento apical del lóbulo superior derecho (imagen 85), sin cambios respecto a examen previo. Superficies pleurales y pericárdicas conservadas, sin evidencias de derrame. Linfonodos mediastínicos no mayores de 10 mm, sin cambios respecto a examen previo. Nódulo de 10 mm mediastínico anterior prevascular, sin cambios, puede corresponder a linfonodo o ser de origen tímico, sin variaciones. Ateromatosis del cayado aórtico. Grandes vasos mediastínicos de trayecto y calibre conservado. Corazón de tamaño normal. Mínimo engrosamiento pericárdico. Esqueleto visible sin alteraciones infiltrativas. Espondilosis dorsal baja. Pequeños nódulos tiroideos, uno calcificado a izquierda.

Impresión:
Ateromatosis aórtica. Pequeños nódulos tiroideos.